TOMOGRAFÍA COMPUTADA DE TÓRAX
HALLAZGOS: Árbol tráqueo-bronquial principal permeable. Engrosamiento septal interlobulillar liso, mayor en los lóbulos superiores, con algunos focos pequeños de vidrio esmerilado. Atelectasia de gran parte de los lóbulos inferiores, mayor a izquierda. No se observa nódulos sospechosos ni focos de condensación. Derrame pleural bilateral, leve a derecha y moderado a izquierda. Corazón de tamaño algo aumentado, por crecimiento de aurícula izquierda. Pericardio sin alteraciones. Grandes vasos mediastínicos de trayecto y calibre normal. No se observa linfonodos mediastínicos aumentados de tamaño. No se observa lesiones del esqueleto óseo.
IMPRESIÓN: Signos de congestión pulmonar. Derrame pleural bilateral, mayor a izquierda, junto a atelectasias pasivas bibasales.